TC de tórax

Descripción de hallazgos:
No se observa flap de disección aórtica ni doble lumen, tampoco hematoma mural. En la aorta descendente proximal se identifica una dilatación aneurísmatica focal de 39 mm. Placas de ateroma calcificadas en aorta, ramas supraaórticas y arterias coronarias. Medidas de la aorta: Segmento Medida (mm) Anillo valvular aórtico 27 x 23 Porción sinusal 37 Union sinotubular 27 Aorta ascendente proximal 35 Aorta ascendente distal 34 Arco aórtico transverso 31 Arco aórtico distal 26 Istmo 28 Huso aórtico 39 Aorta descendente 25 Tronco de la arteria pulmonar de 26 mm de diámetro. Corazón de tamaño normal. Pericardio sin alteraciones. Arterias coronarias de origen convencional, permeables en trayecto proximal, presentan placas calcificadas. Linfonodos mediastínicos de tamaño normal. Superficies pleurales lisas. Árbol traqueo-bronquial principal permeable. No se observa imágenes de condensación ni nódulos. Impactacion mucosa bronquial en LID, sin significado patológico. Múltiples fracturas costales consolidadas a izquierda, de arcos posteriores y laterales.

Impresión diagnóstica:
No hay evidencia de diseccion, hematoma mural ni ulcera penetrante de aorta toracica. Dilatación leve de la aorta descendente proximal, estable desde examen previo, cuyas características sugieren un huso aortico (variante anatomica). Ateromatosis aortocoronaria.